Tomografía computada de tórax

Hallazgos:
Tráquea y bronquios permeables, de calibre conservado. No se observan focos de condensación ni nódulos mayores de 3 mm. Opacidades lineales subpleurales bilaterales y algunos focos de aumento de atenuación en vidrio esmerilado inespecíficos, que pudieran estar en el contexto de una enfermedad intersticial inicial. Superficies pleurales normales, sin derrame. Grandes vasos del mediastino de trayecto normal. Leve aumento de calibre del tronco de la arteria pulmonar, mide 31 mm. La aorta ascendente mide 40 mm y la aorta descendente 23 mm. No se observan placas de ateromas calcificadas en la pared aórtica. Calcificaciones en la válvula aórtica. Corazón aumentado de tamaño a expensas principalmente de las cavidades izquierdas, en particular la aurícula. Linfonodos hiliares y mediastínicos de tamaño normal.

Impresión diagnóstica:
Cardiomegalia. Leve dilatación de aorta ascendente. Valvulopatía aórtica.